Antecedentes: Resección intestinal hace 15 días. Instalación de drenaje izquierdo. Obs empiema pleural derecho.
Hallazgos: Tráquea y bronquios permeables, de calibre conservado. Al comparar con tomografía previa se han agregado opacidades de vidrio esmerilado en ambos lóbulos superiores, posiblemente origen inflamatorio. No se observan imágenes de relleno alveolar. Persiste el derrame pleural derecho, con componente intracisural y algunos contornos convexos que sugiere algún grado de tabicación. En el lado izquierdo se ha instalado catéter de pig-tail. Ha disminuido el derrame de forma significativa. Ascenso del hemidiafragma izquierdo y atelectasias basales en el lóbulo inferior y língula. Aorta torácica y arteria pulmonar sin cambios. Corazón de tamaño normal. Vía venosa con extremo insinuado en aurícula derecha. No se observan adenopatías mediastínicas o hiliares. Esófago moderadamente distendida con líquido y gas en su interior.
Impresión: Opacidades en vidrio esmerilado en los lóbulos superiores que no estaban presentes previamente, sugerentes de un compromiso inflamatorio. Derrame pleural derecho sin cambios significativos al comparar con estudio anterior. Disminución del derrame pleural izquierdo en relación a un catéter de pig-tail instalado a este nivel. Resto del estudio sin cambios.